Informe de TC de tórax

Hallazgos:
Examen técnicamente adecuado, con buena opacificación de la arteria pulmonar y sus ramas. No se observan defectos de llene en el árbol arterial pulmonar compatibles con trombos. Tronco de arteria pulmonar de 20 mm de diámetro. Cámaras cardíacas de tamaño conservado, con relación VD/VI menor a 1. Grandes vasos mediastínicos sin alteraciones. No identifico adenopatías mediastínicas. Árbol traqueo-bronquial principal permeable. En comparación con estudio previo persisten opacidades parenquimatosas de similar extensión, con compromiso en todos los lóbulos pulmonares, mayor hacia las bases, con disminución del componente de condensación, predominando el vidrio esmerilado. Superficies pleurales y pericardio sin alteraciones. Esqueleto torácico sin lesiones traumáticas ni destructivas.

Impresión:
Examen sin evidencias de tromboembolismo pulmonar. Hallazgos compatibles con neumonía COVID 19, con menor compromiso condensante, predominando el vidrio esmerilado.